Informe de TC de tórax

Descripción de hallazgos:
Árbol traqueo-bronquial principal permeable. No se observa focos de condensación ni nódulos pulmonares de carácter sospechoso. Engrosamientos pleuroparenquimatosos pulmonares bilaterales de distribución medio - superior, asociados a algunas bronquiolectasias por tracción adyacentes. No se observa panal. Corazón de tamaño aumentado a expensas de las aurículas. Calcificaciones en arterias coronarias. No se observa derrame pleural ni pericárdico. Grandes vasos mediastínicos de trayecto y calibre normales. Ateromatosis calcificada de la aorta y troncos supraaórticos. Tronco de arteria pulmonar mide 31 mm. No se observan linfonodos mediastínicos aumentados de tamaño. Esqueleto torácico sin lesiones. Tiroides aumentada de tamaño, con nódulos bilaterales.

Impresión:
Hallazgos sugerentes de fibroelastosis pleuropulmonar. Ateromatosis aortocoronaria y de troncos supraaórticos. Dilatación biauricular. Leve dilatación del tronco de la arteria pulmonar. Bocio nodular.